Informe de TC de tórax
Antecedentes: Neoplasia gástrica. Se compara con tomografía de 26 de abril de 2018.
Descripción de hallazgos: Tráquea y bronquios permeables. No se observan focos de condensación. Al menos diez nódulos pulmonares pequeños, de contornos bien delimitados, no mayores de 5 mm que no presentan cambios al comparar con estudio anterior. Superficies pleurales normales. Vía venosa en vena cava superior. Aorta torácica y arteria pulmonar de calibre conservado. Corazón de tamaño normal. No se observan adenopatías hiliares o mediastínicas. Linfonodos cervicales inferiores y axilares normales. Tiroides de estructura heterogénea. Estructura ósea sin lesiones destructivas o infiltrativas. Fracturas costales derechas consolidadas. Cambios degenerativos de columna dorsal con osteofitos prominentes. Nódulo de mama derecha de 13 mm, lobulado, sin variaciones. Atrofia de músculos infraespinosos.
Impresión: Pequeños nódulos pulmonares bilaterales inespecíficos sin cambios al comparar con estudio anterior. Nódulo de mama derecha sin variaciones.